TC DE TÓRAX

DESCRIPCIÓN DE HALLAZGOS:
Árbol traqueo-bronquial principal permeable. Opacidades en vidrio esmerilado de distribución periférica y peribroncovascular que comprometen todos los lóbulos pulmonares, algunos de ellos condensantes. Se acompañan de bandas parenquimatosas subpleurales. Superficies pleurales y pericardio sin alteraciones. Corazón de tamaño normal. Ateromatosis coronaria. Grandes vasos mediastínicos de trayecto y calibre normales. Placas ateroma calcificadas de la aorta, arco aórtico y vasos supraaórticos. No se observan linfonodos mediastínicos aumentados de tamaño. Espondilosis dorsal. Esqueleto torácico sin lesiones traumáticas ni de aspecto agresivo. Hernia hiatal. Colelitiasis con calcificación parietal de la vesícula. Adenoma suprarrenal izquierdo de 11 mm.

IMPRESIÓN DIAGNÓSTICA:
Hallazgos altamente sugerentes de neumonía por COVID-19. Ateromatosis aortocoronaria. Espondilosis dorsal. Hernia hiatal. Adenoma suprarrenal izquierdo. Colelitiasis con vesícula en porcelana.